Descripción de hallazgos: Se logra adecuado contraste a nivel de arteria pulmonar y ramas segmentarias. No se observan defectos de llene sugerentes de trombos. Arteria pulmonar a nivel de la bifurcación de calibre normal, mide 22 mm. La aorta ascendente mide 30 mm y la aorta descendente mide 23 mm. Ventrículo izquierdo aumentado de tamaño. No se observa desviación de septo. La relación VD/VI menor a 1. Árbol tráqueo-bronquial principal permeable. Grandes vasos mediastínicos de trayecto y calibre normal. Derrame pleural bilateral moderado, mayor a izquierda, con condensación a nivel del segmento posterior del LID, y del segmento superior del LII. No se observa linfonodos mediastínicos aumentados de tamaño. Derrame pericárdico leve. Discreta cantidad de líquido retro-esternal. Sutura de alambre esternal con asas continuas. Hernia hiatal.
Impresión diagnóstica: Examen negativo para tromboembolismo pulmonar. Derrame pleural bilateral moderado, mayor a izquierda, asociado a condensaciones segmentarias de ambos lóbulos inferiores. Derrame pericárdico leve.